Informe de TC de tórax
Hallazgos: Tráquea y bronquios principales permeables. Pulmones adecuadamente insuflados. En el lóbulo medio se identifica una imagen nodular de 5 mm de diámetro que se bifurca, con aspecto de impactación mucosa de un bronquio subsegmentario. Grandes vasos mediastínicos de trayecto y calibre normales. La arteria pulmonar mide 25 mm. Escasas placas de ateroma calcificadas aorto-coronarias. No se observan adenopatías mediastínicas ni hiliares. Corazón de tamaño normal. No se observa derrame pericárdico. No se observa derrame pleural ni neumotórax. Estructura ósea sin hallazgos relevantes que consignar.
Impresión diagnóstica: Pequeño nodulo del lóbulo medio con aspecto de impactación mucosa.